Informe de TC de tórax

Hallazgos:
Tráquea y bronquios principales permeables, con secreciones mucosas parietales. Múltiples nódulos de hasta 7 mm, algunos calcificados de aspecto benigno, distribuidos de forma bilateral, mayor a derecha, sin cambios con respecto a estudio previo. No han aparecido nuevos nódulos ni focos de condensación. Cambios post quirúrgicos en ambos lóbulos pulmonares izquierdos, sin cambios. Trazas de enfisema centrolobulillar. No se identifica derrame pleural ni pericárdico. Corazón de tamaño normal. Calcificaciones coronarias. Grandes vasos mediastínicos permeables, de calibre conservado. Arco aórtico y aorta con placas irregulares, sin estenosis significativa. No se observan linfonodos mediastínicos, axilares o hiliares aumentados de tamaño. Secuela de fractura del 3° arco anterior costal izquierdo. No se observan lesiones óseas infiltrativas. Reservorio de quimioterapia pectoral derecho, con extremo distal en vena cava superior.

Impresión:
Nódulos pulmonares estables. Ateromatosis aórtica y coronaria.